INFORME DE TC DE TÓRAX

HALLAZGOS:
Árbol traqueo-bronquial principal permeable. Bronquiectasias cilíndricas en la língula y del lóbulo medio. Disminución de volumen del hemitórax derecho, principalmente del lóbulo superior derecho, sin evidentes signos de lobectomía y con múltiples fracturas costales de aspecto antiguo. No se observan focos de condensación. Nódulos pulmonares calcificados en los segmentos basales del lóbulo inferior derecho y algunos focos parcheados de vidrio esmerilado en ambos lóbulos inferiores. Superficies pleurales y pericardio sin alteraciones. Corazón de tamaño normal. Electrodos de marcapaso bicameral con extremos en aurícula y ventrículo derechos. Dilatación del tronco de la arteria pulmonar, mide hasta 32 mm. Resto de los grandes vasos mediastínicos de trayecto y calibre normales. Defectos de llene hipodenso y central de la rama de la arteria pulmonar para los segmentos basales posterior, lateral y anterior derechos. No se observan linfonodos mediastínicos aumentados de tamaño.

IMPRESIÓN DIAGNÓSTICA:
Signos de tromboembolismo pulmonar agudo derecho, con leve dilatación del tronco de la arteria pulmonar. Bronquiectasias cilíndricas bilaterales. Algunos signos de edema pulmonar. Cambios postquirúrgicos en el lóbulo superior derecho.